Hallazgos: Árbol tráqueo-bronquial principal permeable. Grandes vasos mediastínicos de trayecto y calibre normal. Finas bandas atelectásicas en la base izquierda. Nodulo de 3 mm de diámetro en el segmento posterior del LSD. No se observa derrame pleural. No se observa linfonodos mediastínicos aumentados de tamaño. Corazón de tamaño normal.
Impresión: Pequeños nodulos pulmonares de naturaleza indeterminada. No se observa signos sugerentes de aspergillosis invasiva.